Informe de TC de tórax

Hallazgos:
Árbol tráqueo-bronquial principal permeable. Se han retirado los tubos de drenaje pleural. HA disminuido significativamente el derrame al comparar con examen previo. En la región posterior persiste un lóculo de similar cuantía que en estudio del día 5 de Junio (abdomen-pelvis), con aire en su espesor, que ocupa en mayor proporción la región basal. Su volumen se estima en 110 ml. aprox. Hacia anterior hay otros dos lóculos de menor tamaño con volúmenes estimados de 40 y 10 ml. respectivamente. Leve derrame pleural izquierdo, sin signos de complicación. Condensación y atelectasias parciales de lóbulo medio y lóbulos inferiores, mayor a derecha. Corazón de tamaño normal. No se observa derrame pericárdico. Linfonodos mediastínicos e hiliares levemente aumentados de tamaño. Grandes vasos mediastínicos de trayecto y calibre normal. Catéter venoso central yugular derecho insinuándose en aurícula derecha. Sonda esofágica con extremo en duodeno.

Impresión:
Derrame pleural derecho tabicado con persistencia de tres loculaciones, la mayor de ellas posterior basal, con aire en su espesor. Leve derrame pleural izquierdo. Atelectasias parciales de ambos lóbulos inferiores y del lóbulo medio. Linfonodos mediastínicos e hiliares derechos levemente aumentados de tamaño.